Tomografía computada de tórax

Descripción de hallazgos:
La aorta torácica es de calibre y trayecto normal, en su segmento ascendente, mide 26 mm y en su porción descendente supra diafragmática mide 22 mm. No se observan flap de disección, hematomas intramurales ni ulceras penetrantes. En particular no se observan placas de ateroma. Normal nacimiento de los troncos supra aórticos, sin alteraciones. Arteria pulmonar mide 32 mm. No se demostró malformaciones vasculares pulmonares ni mediastínicas. Corazón de tamaño aumentado de forma global, con adecuada relación ventrículo derecho, ventrículo izquierdo. Pericardio fino, sin lesiones. No se observan linfonodos mediastínicos aumentados de tamaño. Nódulo paratraqueal supraclavicular derecho, de 14 mm, y atenuación homogénea cercana a la del agua, que no realzan tras la administración de medio de contraste. Vía aérea central permeable. No se observan imágenes de condensación, derrame pleural ni neumotórax. Pleura lisa. Esqueleto óseo torácico sin lesiones.

Impresión:
No se demostró malformaciones vasculares torácicas. Pequeña lesión de aspecto quística paratraqueal alta derecha, posiblemente un quiste de duplicación no complicado.